Tomografía computada de tórax

Hallazgos:
Enfisema subcutáneo y de planos grasos profundos a nivel cervical bajo y toráxico superior derecho que se continua con moderado neumomediastino que compromete el mediastino anterior, medio y posterior, rodeando la tráquea, el esófago y los grandes vasos. Árbol traqueo-bronquial principal permeable. Pulmones adecuadamente insuflados, sin imágenes de condensación ni nódulos. Superficies pleurales y pericardio sin alteraciones. Corazón de tamaño normal. Grandes vasos mediastínicos de trayecto y calibre normales. No se observan linfonodos mediastínicos aumentados de tamaño. Esqueleto torácico sin lesiones.

Impresión diagnóstica:
Moderado neumomediastino asociado a enfisema de planos grasos .